TC de tórax
Hallazgos: Se obtuvo adecuada representación de la aorta torácica, la que muestra calibre normal, sin alteraciones parietales. Troncos supraaórticos con secuencia de origen convencional, permeable en segmentos visibles. Vía aérea principal permeable. Nódulo sólido de 4 mm en segmento apicoposterior de lóbulo superior izquierdo (imagen 46). No se observan imágenes de condensación. Atelectasia plana del lóbulo inferior derecho. Superficies pleurales sin alteraciones. Corazón de tamaño normal. Pericardio sin alteraciones. Vena cava superior, y segmento intratorácico de la vena cava inferior permeables. Grandes vasos mediastínicos e hiliares de trayecto y calibre conservado. Placas de ateroma en aorta descendente. No se observan linfonodos mediastínicos e hiliares aumentados de tamaño. Linfonodo paraaórtico de 8 mm. Esqueleto torácico sin evidencias de lesiones infiltrativas.
Impresión diagnóstica: Nódulo pulmonar inespecífico. Ateromatosis de aorta descendente. Adenopatía paraortica.